Hallazgos:
Tráquea y bronquios principales permeables, de calibre levemente disminuido, con tubo de traqueostomía in situ, cuyo extremo distal se encuentra a 4,1 cm de la carina. Se observan focos de condensación, con disminución de volumen en lóbulo medio derecho, segmentos superior y posterior de lóbulo inferior derecho, los que impresionan de mayor cuantía que lo descrito en estudio previo. Además, se observa pequeño foco de condensación en segmento basal posterior y superior de lóbulo inferior izquierdo. Leve a moderado derrame pleural derecho de similar cuantía que en estudio anterior. No se identifica neumotórax. Grandes vasos de calibre y trayecto normal. La aorta ascendente mide 26 mm y la descendente 21 mm. El tronco de la arteria pulmonar mide 27 mm. Vía venosa subclavia, con extremo distal en aurícula derecha. Aumento de tamaño de la aurícula izquierda. Moderado derrame pericárdico con algunas calcificaciones asociado hacia la región posterolateral. No se observan linfonodos mediastínicos aumentados de tamaño. Leve neumomediastino.

Impresión:
Condensación atelectásica del lóbulo medio e inferior derechos, de leve mayor tamaño que en estudio previo. Derrame pleural derecho. Derrame pericárdico moderado.